Tomografía computada de tórax
Hallazgos: Árbol traqueobronquial principal permeable. Bronquio traqueal para el segmento apical del lóbulo superior derecho, como variante anatómica. Persisten los nódulos pulmonares sólidos bilaterales previamente descritos, con incremento de tamaño de uno cavitado de 9 mm en el segmento basal posterior del LII (imagen 216, previamente medía 7 mm) No han aparecido nuevos nódulos mayores de 2 mm. Cambios postquirúrgicos en el lóbulo inferior derecho. Linfonodos mediastínicos menores de 10 mm. Superficies pleurales y pericardio sin alteraciones. Corazón de tamaño normal. Esqueleto torácico sin lesiones de aspecto agresivo o infiltrativo. Catéter de quimioterapia con extremo distal en vena cava superior.
Impresión: Nódulos pulmonares descritos compatibles con metástasis presentando leve aumento de tamaño uno cavitado del LII. Resto del estudio sin cambios.